Tomografía computada de tórax
Hallazgos: Árbol traqueo-bronquial principal permeable. Pulmones adecuadamente insuflados, sin imágenes de condensación. Opacidades lineales con algunas bronquiectasias por tracción, asociadas a opacidad en vidrio esmerilado y engrosamiento septal en el LII y en menor medida en la porción inferior de la língula y en el lóbulo medio. Atelectasia subsegmentaria en segmento basal posterior del LID. Nódulos pulmonares calcificados de 5 y 3 mm en el segmento superior y basal lateral del LII respectivamente. No se observa derrame pleural ni pericárdico. Corazón de tamaño normal. Grandes vasos mediastínicos de trayecto y calibre normales. Leve ateromatosis cálcica aórtica. Adenopatías subcarinales de hasta 12 mm. Esqueleto torácico sin alteraciones significativas.
Impresión diagnóstica: Hallazgos descritos en LII plantean diagnostico diferencial de linfangitis carcinomatosa versus foco inflamatorio, se sugiere controlar.